TC de tórax
Hallazgos: Arbol tráqueo bronquial principal permeable. Pulmones adecuadamente insuflados. Se identifican múltiples nódulos y micronódulos pulmonares de distribución al azar bilaterales, y un nódulo sólido dominante de márgenes espiculados ubicados en segmentos posterior y apical del lóbulo inferior izquierdo, de 25 mm. el cual contacta la pleura. No se identifican focos de condensación. Superficies pleurales sin alteraciones. Corazón de tamaño normal. Pericardio sin alteraciones. Grandes vasos mediastínicos de trayecto y calibre normales. Placas de ateroma calcificadas en el arco aórtico y coronarias. Hernia hiatal por deslizamiento. No se identifica linfonodos mediastínicos aumentados de tamaño. Múltiples lesiones oseas líticas en el esqueleto visible.
Impresión: Neoplasia diseminada, con implantes pulmonares bilaterales y óseos. La lesión del LII es sugerente de un primario broncogénico, si bien no se puede descartar corresponda a implante secundario. Hernia hiatal por deslizamiento.